Informe de TC de tórax
Hallazgos: Traquea y bronquios permeables, de calibre conservado. No se observan focos de condensación ni nódulos sospechosos. Ascenso del hemidiafragma derecho y bandas atelectásicas basales mayor en el lado derecho. Grandes vasos del mediastino sin variaciones. No se observan defectos de llene en al circulación pulmonar que sugieran trombos. El tronco de la arteria pulmonar mide 26 mm. Corazón de tamaño normal. La relación ventrículo derecho - ventrículo izquierdo es menor de 1. Leve cantidad de líquido pericárdico, presente también en estudio anterior. No se observa derrame pleural. Colédoco y colelitiasis con dilatación de la vía biliar intra y extrahepática.
Impresión diagnóstica: Examen sin hallazgos sugerentes de tromboembolismo pulmonar. Colelitiasis y coledocolitiasis asociado a dilatación de la vía biliar intra y extrahepática.